TC de tórax

Hallazgos:
Examen técnicamente adecuado, con buena opacificación de la arteria pulmonar y sus ramas. Se identifica defecto de llene central en las ramas arteriales su subsegmentarias para los segmentos medial del lóbulo medio, superior y basal anterior del lóbulo inferior derecho, compatibles con trombos agudos. Se identifica además defectos de llene periférico en las ramas arteriales para los segmentos basal posterior y superior de lóbulo inferior derecho y algunas bandas hipodensas en el origen de esta última, compatibles con trombos crónicos. Tronco de la arteria pulmonar de 32 mm de diámetro. Cámaras cardiacas de tamaño conservado, con relación VD/VI < 1. No han aparecido focos de condensación, derrame pleural ni neumotórax. El resto del estudio no muestra nuevos hallazgos de relevancia que consignar.

Impresión:
Hallazgos compatibles con tromboembolismo pulmonar de tipo crónico reagudizado, asociado a prominencia del tronco arteria pulmonar, lo que puede estar en el contexto de hipertensión pulmonar. Resto estudio sin cambios.